Informe de TC de tórax

Antecedentes clínicos:
Absceso parafaringeo, mediastinitis secundaria, empiema . Se compara con examen previo del 23-06-2016

Descripción de hallazgos:
Tráquea y bronquios permeables. Se ha instalado un tubo endotraqueal con su extremo distal a 53 mm de la carina. Ha disminuido el neumomediastino visto en examen previo, actualmente sólo compromete el compartimiento anterior. Persiste aumento difuso de densidad del tejido adiposo y moderada cantidad de líquido mediastínico. No se observa colecciones definidas. Persiste derrame pleural en la región posterior basal derecha, actualmente sin gas y de menor cuantía, aunque de contorno convexo. Neumotórax derecho leve, de mayor cuantía que en examen previo, se han instalado dos tubos pleurales, ambos con extremos distales en la región superior del espacio pleural. Moderado derrame pleural derecho, mayor que en examen previo, también de contorno convexo. Atelectasias parciales de los lóbulos inferiores. Han aparecido dos opacidades nodulares periféricas de relleno alveolar en el segmento apical del lóbulo superior derecho, mal delimitadas, con tenue vidrio esmerilado periférico, con algunas bronquiolectasias e imágenes quísticas en su interior. La de ubicación más anterior presenta comunicación del bronquio subsegmentario con el espacio pleural (imagen 50). Bronquiectasias cilíndricas en la región central del lóbulo medio, sin cambios. Aorta torácica y arteria pulmonar de calibre conservado, ateromatosis aortocoronaria. Corazón de tamaño normal. Algunos linfonodos mediastínicos de hasta 10 mm paratraqueales bilaterales. No se identifica lesiones óseas destructivas. Extenso enfisema de partes blandas de la pared torácica derecho. Se han instalado tubos de drenaje cervicales y un catéter venoso izquierdo con su extremo distal en vena cava superior. Defecto de llene hipodenso de la vena braquiocefálica derecha.

Impresión:
Control de mediastinitis con disminución del neumomediastino. Derrame pleural derecho moderado de menor cuantía, loculado. Aparición de moderado derrame pleural izquierdo, también con signos de loculación. Neumotórax derecho de leve mayor cuantía, con signos de fístula broncopleural en el lóbulo superior derecho. Opacidades alveolares en el lóbulo superior derecho de reciente aparición, que pueden ser de origen inflamatorio. Signos de trombosis de vena braquiocefálica derecha.